HALLAZGOS: Disminución del tamaño de la masa pulmonar del segmento apical del lóbulo superior derecho, con aumento de necrosis intratumoral. Actualmente mide 4,2 cm en su diámetro mayor. Se mantiene invasión del mediastino, con aparición de lesiones líticas en cuerpos vertebrales adyacentes (T1, T2 y T3). Discreto aumento de las imágenes reticulares centrolobulillares en el parenquima pulmonar adyacente a la masa. Arbol traquoebronquial principal permeable a excepción de la amputación del bronquio del segmento apical del LSD por compromiso de la masa descrita. Enfisema pulmonar centrolobulillar y paraseptal. Reticulo intralobulillar, asociado a bronquiolectasias por tracción y signos de panalización de predominio periférico y de los lóbulos inferiores. Linfonodos paratraqueales y subcarinales, el mayor de 14 mm en su diámetro menor. No se observa derrame pleural ni neumotórax. Grandes vasos mediastínicos de trayecto y calibre normal. Ateromatosis cálcica de la aorta Corazón de tamaño normal.
IMPRESIÓN DIAGNÓSTICA: Disminución del tamaño tumoral y aumento del componente de necrosis. Lesiones de carácter lítico en cuerpos vertebrales de columna dorsal Enfermedad pulmonar difusa con fibrosis y enfisema